TOMOGRAFÍA COMPUTADA DE TÓRAX
HALLAZGOS: Árbol traqueo-bronquial principal permeable. Pulmones adecuadamente insuflados, no se observa condensación. Nódulo de 4 mm adyacente la cisura menor (imagen 156) con características de linfonodos típico. Leve enfisema paraseptal apical derecho, y enfisema centrolobulillar lingular izquierdo, de aspecto buloso. Superficies pleurales y pericardio sin alteraciones. Corazón de tamaño normal. Grandes vasos mediastínicos de trayecto y calibre normales. Ateromatosis cálcica aortica y coronaria. No se observan linfonodos mediastínicos aumentados de tamaño. Esqueleto torácico sin lesiones traumáticas ni infiltrativas evidentes. La imagen de abdomen superior se observa adenoma suprarrenal izquierdo ya conocido.
IMPRESIÓN: Enfisema pulmonar leve. Ateromatosis aortocoronaria. Pequeño nódulo pulmonar de aspecto benigno (linfonodo).